Informe de TC de tórax

Hallazgos:
Examen tecnicamente limitado por artefacto de movimiento del paciente, en este contexto; Tubo endotraqueal monobronquial derecho. Grandes vasos mediastínicos de trayecto y calibre normal. Pulmones hipoinsuflados,. Extensos focos de condensación en ambos lóbulos inferiores, mayor a izquierda. No se observa derrame pleural. No se observa linfonodos mediastínicos aumentados de tamaño. Corazón aumentado de tamaño. Engrosamiento pleural inespecifico en el sector basal anterior del hemitorax derecho.

Impresión:
Tubo endotraqueal monobraonquial derecho. Focos de condensación en ambos lóbulos inferiores, compatibles con neumonía.